Descripción de hallazgos:
Marcado artefacto por movimiento respiratorio y cardíaco, que deteriora la calidad del estudio. Adecuado contraste de la arteria pulmonar principal. No se observan defectos de llene sugerentes de trombos en las ramas arteriales pulmonares principales. Tronco arterial pulmonar de calibre normal. Corazón de tamaño conservado, con una relación VD/ VI menor de 1. No se observa derrame pericárdico. Aorta torácica de calibre normal. Troncos supraaórticos permeables en su origen, elongados. No se observa adenopatías mediastínicas, hiliares ni axilares. Derrame pleural laminar bilateral. Vía aérea principal permeable. No se observa focos de condensación. Atelectasia bibasales. Sonda enteral avanzada a abdomen. Esqueleto torácico sin lesiones destructivas. No se visualiza el lóbulo tiroideo izquierdo.

Impresión:
Sin evidencias de tromboembolismo pulmonar. Derrame pleural laminar bilateral.